Hallazgos: Adquisición con artefactos de movimiento lo cual degrada la calidad de la imagen. Árbol tráqueo-bronquial principal permeable. Pulmones hipoinsuflados, con opacidades de relleno alveolar y en vidrio esmerilado periboncovasculares y algunas de localización periférica difusas, de predominio en lóbulos superiores. Extenso derrame pleural bilateral asociado a condensaciones atelectásicas bibasales. Adenopatías paratraqueales inferiores derecha, subcarinales y paraórticas de hasta 11 mm. Dilatación del tronco de la arteria pulmonar hasta 36 mm. Hipodensidad de cámaras cardiacas sugerentes de anemia. Corazón de tamaño normal.
Impresión: Focos de condensación y opacidades en vidrio esmerilado difusas que dado el contexto del paciente pudiesen corresponder a focos de hemorragia alveolar. Derrame pleural severo bilateral asociado a atelectasia de segmentos basales. Adenopatías mediastínicas. Dilatación del tronco de la arteria pulmonar.